TOMOGRAFÍA COMPUTADA DE TÓRAX

HALLAZGOS:
Vía aérea central permeable. Pulmones hipoinsuflados y artefacto de movimiento que limita el estudio. Extensas opacidades en vidrio esmerilado difuso con respeto de las zonas antideclive, asociadas a focos de condensación en lóbulos inferiores y aspecto posterior de los superiores. Engrosamiento septal liso de predominio en lóbulos superiores configurando áreas con morfología en empedrado. Quiste aéreo de 15 mm en segmento medial del LID. Superficies pleurales y pericardio sin alteraciones. Corazón de tamaño normal. Calcificaciones en el plano valvular aórtico. Grandes vasos mediastínicos de trayecto y calibre normales. Calcificaciones parietales en aorta, troncos supraaórticos y coronarios. Adenopatía paratraqueal inferior derecha de 11 mm. No se observa lesiones óseas destructivas. Cambios degenerativos de la columna dorsal y cervical. Disminución de la densidad hepática en forma difusa. Lesión nodular exofítica renal izquierdo de 10 mm, no caracterizable en este estudio no contrastado.

IMPRESIÓN:
Hallazgos pulmonares inespecíficos para neumonía por COVID-19, por lo que se debe considerar este y otros diagnósticos diferenciales. Signos tomográficos de edema pulmonar. Ateromatosis aortocoronaria y de troncos supraaórticos. Esteatosis hepática difusa.